HALLAZGOS:
Vía aérea principal permeable. No se observa focos de condensación. Nódulos pulmonares sólidos (dos) de 4 mm en el segmento apicoposterior del lóbulo superior izquierdo (imágenes 64 y 96), de 4 mm en el segmento apical del lóbulo superior derecho (66) y en el segmento basal lateral del lóbulo inferior izquierdo (154), de 5 mm en el segmento basal lateral del lóbulo inferior derecho (189) y en el segmento anterior del lóbulo superior izquierdo (58). Un nódulo calcificado en el segmento basal posterior del lóbulo inferior izquierdo, benigno. Retículo subpleural bilateral asociado a algunas bronquiolectasias por tracción en lóbulo medio, língula y lóbulos inferiores, sin panalización, con algunas osificaciones dendritiformes bibasales, este compromiso presenta leve gradiente craneocaudal. No se observa derrame pleural. Pequeñas hernias diafragmáticas posteriores con contenido adiposo. Grandes vasos mediastínicos permeables y de calibre normal, placas de ateroma calcificadas y no calcificadas parietales aórticas y en troncos supraaórticos, algunas de superficie irregular. Corazón de tamaño normal, calcificaciones en válvula aórtica. No se observa derrame pericárdico. Linfonodos mediastínicos de tamaño normal, algunos calcificados. Masa sólida mamaria izquierda de aproximadamente 32 x 34 mm, asociada a algunas adenopatías axilares ipsilaterales, la mayor de 22 mm en el eje mayor. Pequeño linfonodo en cadena mamaria interna derecha de 4 mm. Sin lesiones óseas de carácter agresivo.

IMPRESIÓN:
Masa mamaria izquierda de aspecto neoplásico asociada a adenopatías axilares ipsilaterales. Pequeños nódulos pulmonares bilaterales de naturaleza indeterminada. Enfermedad pulmonar difusa con algunos elementos de fibrosis, con patrón de probable UIP. Ateromatosis aórtica.